HALLAZGOS:
Examen técnicamente adecuado. Aorta torácica de calibre y trayecto conservados en todos sus segmentos, sin flap de disección, aneurismas ni estenosis. Tronco de la arteria pulmonar de 25 mm de diámetro, sus ramas no presentan defectos de llene compatibles con trombos. Corazón de tamaño normal. Leve ateromatosis coronaria. Linfonodos mediastínicos de tamaño normal. Superficies pleurales y pericardio sin alteraciones. Árbol traqueo-bronquial principal permeable. Pulmones adecuadamente insuflados, sin imágenes de condensación ni nódulos. Cambio degenerativos multisegmentarios de la columna dorsolumbar. En las imágenes abdominales se identifica un quiste simple de 12 mm en el riñón izquierdo.

IMPRESIÓN:
Examen sin signos de disección aórtica. Leve ateromatosis coronaria.